Informe de TC de tórax

Hallazgos:
Vía aérea principal permeable, con secreciones en el lumen y algunas impactaciones mucosas de la vía aérea distal. Leve enfisema pulmonar paraseptal. No se observa focos de condensación ni nódulos pulmonares. Grandes vasos mediastínicos permeables y de calibre normal. Calcificaciones parietales aórticas. No se observa derrame pleural. Corazón de tamaño normal, no se observa derrame pericárdico. Calcificaciones en arterias coronarias. No se identifican adenopatías. Lesión esclerótica en el aspecto posterior del cuerpo vertebral T8, trabeculada, expande discretamente la cortical y se extiende al pedículo izquierdo, no presenta reacción perióstica ni componente de partes blandas asociado.

Impresión:
Enfisema pulmonar. Ateromatosis aortocoronaria. Lesión del cuerpo vertebral T8, inespecífica, pudiera corresponder a un hemangioma o ser de origen secundario.